Tomografía computada de tórax
Descripción de hallazgos: En el territorio vascular pulmonar no se observan defectos de llene que sugieran trombos. El tronco de la arteria pulmonar levemente aumentada de calibre, mide 31 mm. Corazón levemente aumentado de tamaño. La relación VD - VI es menor de 1. Electrodos marcapasos con extremo en aurícula y VD. Aorta torácica de trayecto y calibre conservado. Placas de ateroma en la pared aórtica y en arterias coronarias. Tráquea y bronquios permeables. No se observan focos de condensación o nódulos mayores de 3 mm. Quiste del espacio aéreo aislado en el lóbulo superior izquierdo, de 15 mm. Reticulado y vidrio esmerilado de predominio superior, periférico, asociado algunas dilataciones bronquiales. Derrame pleural bilateral leve, sin signos de tabicación y con leve atelectasia pulmonar adyacente. Mínimo engrosamiento de septos interlobulillares. Linfonodos mediastínicos e hiliares levemente aumentados de tamaño. Estructura ósea sin lesiones.
Impresión diagnóstica: Examen sin hallazgos sugerentes tromboembolismo pulmonar Cardiomegalia leve. Leve derrame pleural bilateral. Enfermedad intersticial inicial de predominio superior con patrón no específico.